Informe de TC de tórax
Hallazgos: Válvula aórtica sin calcificaciones, de morfología habitual, presenta diámetro de 30 mm la raíz y 27 mm aorta ascendente. Arco aórtico de calibre normal con origen convencional de los troncos supraaórticos se ven permeables con ateroma leve. Ateroma leve de la aorta descendente torácica, la que es de calibre normal, alcanzando un diámetro de 30 mm en unión toracoabdominal. Arteria coronaria origen convencional con ateromatosis cálcica difusa. Arteria pulmonar de calibre conservado. No hay adenopatías mediastínicas. Pulmones adecuadamente insuflados con enfisema leve. Opacidades centrolobulillares de esmerilado de lóbulos superiores, consistente con bronquiolitis. Nódulo en vidrio esmerilado puro del lóbulo inferior izquierdo, de 8 mm (imagen 220).
Impresión: Ateromatosis aortocoronaria. No se demostró dilataciones aneurismáticas en la aorta torácica. Enfisema pulmonar de leve cuantía. Nódulo pulmonar sub sólido, de naturaleza indeterminada, se sugiere controlar.